Hallazgos:
Árbol tráqueo-bronquial principal permeable. No se observa imágenes de condensación. Imagen ovalada paracisural izquierda de 4 mm (Imagen 154), con características de linfonodo intrapulmonar, evidenciado en estudios previos. Ha aparecido una pequeña opacidad focal nodular de 6 mm en el segmento basal posterior del lóbulo inferior izquierdo. Persisten áreas de vidrio esmerilado en el lóbulo inferior derecho, sin cambios significativos. Ateletasia subsegmentaria en el lóbulo inferior derecho, sin cambios. No se observa atelectasias lingulares. Mínimo enfisema paraseptal apical bilateral sin cambios. Superficies pleurales y pericardio sin alteraciones. Corazón aumentado de tamaño de forma global. Grandes vasos mediastínicos de calibre y trayecto habituales. Ateromatosis cálcica aórtica, de vasos supra aórticos y de arterias coronarias. No se identifica linfonodos mediastínicos aumentados de tamaño. Secuela de fractura de 11° arco costal posterior izquierdo. No se observa otras lesiones óseas traumáticas ni infiltrativas evidentes. Reservorio de quimioterapia en región pectoral derecha con catéter con extremo distal en vena cava superior. Hernia diafragmática posterior izquierda con contenido adiposo.

Impresión:
Pequeña opacidad nodular pulmonar del lóbulo inferior izquierdo, de naturaleza indeterminada. Enfisema pulmonar leve. Tenue vidrio esmerilado en el lóbulo inferior derecho, que puede corresponder a enfermedad pulmonar difusa inicial, sin cambios. Cardiomegalia. Ateromatosis cálcica aortocoronaria y de vasos supraaórticos.